Informe de TC de tórax
Hallazgos: Aorta torácica permeable. Hematoma intramural aórtico que se extiende desde el origen de la arteria subclavia izquierda y se continúa hacia la aorta abdominal , alcanzando un espesor máximo de 14 mm en la aorta torácica descendente a nivel supra diafragmático. Se identifican pequeñas lagunas vasculares en el espesor del hematoma en la aorta torácica descendente, la de mayor tamaño ubicada en su segmento más proximal. No se observan en la aorta torácica imágenes compatibles con disección. La aorta ascendente mide 35 mm de diámetro, el arco aórtico alcanza los 40 mm de diámetro y la aorta descendente torácica alcanza un diámetro máximo de 41 mm en su segmento más proximal. Mínimas placa de ateroma cálcicas en el arco aórtico y en la aorta torácica descendente. Adecuada emergencia y permeabilidad de las arterias coronarias. Vasos supraaórticos permeables, sin imágenes de disección o hematoma intramural. El tronco de la arteria pulmonar mide 23 mm de diámetro. No se identifica defecto de llene de la rama de la arteria pulmonar compatibles con trombos. Corazón de tamaño normal, sin derrame pericárdico. Derrame pleural laminar izquierdo, con densidad líquida. No se observan linfonodos mediastínicos mayores a 10 mm. Árbol traqueo en el principal permeable. Escasas secreciones mucosas en la tráquea. Engrosamiento difuso de la vía aérea periférica. No se observan focos de condensación ni nódulos pulmonares mayores 5 mm. Atelectasia del segmento basal posterior del LII. Bandas atelectásicas subsegmentarias bibasales. Enfisema pulmonar paraseptal bilateral substancial y enfisema centrilobular leve. Vidrio esmerilado difuso, que puede estar en contexto de hipoventilación. No se identifican lesiones óseas agresivas del esqueleto torácico. Catéter venoso central derecho con extremo distal en vena cava superior.
Impresión: Hematoma intramural aórtico tipo B de hasta 14 mm de espesor, con diámetro máximo de 41 mm en la aorta torácica descendente. Derrame pleural laminar izquierdo. Enfisema paraseptal substancial y centrolobulillar leve.